TC de tórax

Hallazgos:
Examen técnicamente adecuado, con buena opacificación de la arteria pulmonar y sus ramas. No se observan defectos de llene en el árbol arterial pulmonar compatibles con trombos. Tronco de la arteria pulmonar de 25 mm de diámetro. Cardiomegalia, con relación VD/VI menor a 1. Grandes vasos mediastínicos sin alteraciones. Ateromatosis cálcica del arco aórtico y de arterias coronarias. No se observan linfonodos mediastínicos aumentados de tamaño. Superficies pleurales y pericardio sin alteraciones. Árbol traqueo-bronquial principal permeable. Pulmones adecuadamente insuflados, se observa foco de condensación atelectásica en segmento posterior del lóbulo superior derecho. Bronquiectasias lóbulo superior derecho. Opacidades en vidrio esmerilado ubicadas a nivel del segmento lateral del lóbulo medio. Bandas atelectásicas subsegmentarias basales bilaterales. Acuñamiento de los cuerpos vertebrales T2, T5 y T7.

Impresión:
Examen sin evidencias actuales de tromboembolismo pulmonar. Foco de condensación atelectásica en lóbulo superior derecho. Opacidades en vidrio esmerilado en segmento lateral del LM, que pueden estar en contexto de un proceso inflamatorio-infeccioso. Bronquiectasias lóbulo superior derecho. Bandas de aspecto atelectásicas subsegmentarias basales bilaterales. Cardiomegalia. Acuñamiento de los cuerpos vertebrales T2, T5 y T7